TOMOGRAFÍA COMPUTADA DE TÓRAX

DESCRIPCIÓN DE HALLAZGOS:
Examen técnicamente adecuado, con buena opacificación de la arteria pulmonar y sus ramas. En el segmento lateral del lóbulo medio se observa un defecto de llene en el árbol arterial pulmonar compatible con trombo. Tronco de la arteria pulmonar de 35 mm de diámetro. Cámaras cardiacas de tamaño conservado, con relación VD/VI < 1. Placas mixtas en el origen de la arteria subclavia izquierda, que disminuyen su diámetro en menos de un 50%. Resto de grandes vasos mediastínicos sin alteraciones. No se observan linfonodos mediastínicos aumentados de tamaño. Superficies pleurales y pericardio sin alteraciones. Árbol traqueo-bronquial principal permeable. Estudio pulmonar limitado por movimiento respiratorio, hipoinsuflado. No se observan imágenes de condensación. Pequeños nódulos subpleurales y cisural derecho, de hasta 3mm, que impresionan corresponder a linfonodos. Atelectasia subsegmentaria del lóbulo medio segmento medial. Lesión esclerótica de aspecto no agresivo, de bordes mal definidos en el quinto arco costal posterior izquierdo de hasta 17mm, sin reacción perióstica, que puede corresponder a foco de enostosis. Resto del esqueleto torácico sin otras lesiones traumáticas ni infiltrativas evidentes. Dispositivo de marcapaso ubicado en hemitórax superior izquierdo, a nivel clavicular, con cables continuos y electrodos con extremos distales en la aurícula derecha, el ventrículo derecho y epicárdico en la pared lateral del ventrículo izquierdo. Incidentalmente, dilatación de la vía biliar, que en el colédoco pancreático mide hasta 9mm, sin factor obstructivo evidente mediante este método.

IMPRESIÓN:
Pequeño trombo segmentario derecho. Severa cardiomegalia con signos de hipertensión pulmonar. Signos de congestión pulmonar leve Leve dilatación de la vía biliar sin factor obstructivo evidente.